Tomografía computada de tórax

Descripción de hallazgos:
Árbol tráqueo-bronquial principal permeable. Grandes vasos mediastínicos de trayecto y calibre normal. Tronco de la arteria pulmonar mide 29 mm. A nivel del arco aortico se observa una placa ateromatosa hipodensa pediculada, posiblemente un accidente de placa. Pulmones bien insuflados, sin imágenes de condensación. Tenue aumento difuso de la densidad en vidrio esmerilado, asociado a imágenes de aumento de grosor del intersticio axial , escasos septos engrosados, y zonas de atropamiento aéreo. Nódulos subpleurales a nivel del lóbulo superior derecho, de hasta 5 mm. No se observa derrame pleural. Adenopatías paratraqueales, paraaorticas e hiliares de hasta 11 mm. Corazón aumentado de tamaño, a expensas de la aurícula izquierda.

Impresión diagnóstica:
Adenopatías mediastínicas compatibles con un síndrome linfoproliferativo. Patrón de aumento de la densidad en vidrio esmerilado , aumento de grosor del intersticio axial sugerente de edema y signos de atrapamiento áereo,